TC de tórax

Descripción de hallazgos:
Árbol tráqueo-bronquial principal permeable. Grandes vasos mediastínicos de trayecto y calibre normal. Pulmones bien insuflados, sin imágenes de condensación. Nódulo de 3 mm en el segmento basal lateral del lóbulo inferior derecho, sin cambios. Nódulo de 3 mm en el segmento basal posterior del lóbulo inferior izquierdo, sin cambios. Nódulo de 3 mm en el segmento apicoposterior del lóbulo superior izquierdo, sin cambios. No se observa derrame pleural. Las adenopatías prevasculares han disminuido de tamaño, a modo de ejemplo la adenopatía lateral a la arteria subclavia izquierda pasó de 13 mm en el estudio previo a 11 mm. La adenopatías paratraqueales superiores izquierdas medían hasta 13 mm, y actualmente hasta 10 mm. Las adenopatías paraesofágicas y la adenopatía supradiafragmática no presentan cambios significativos. No se han agregado nuevas adenopatías. Resto sin cambios significativos

Impresión:
Control de linfoma en tratamiento con disminución del tamaño de algunas de las adenopatías mediastínicas. Pequeños nódulos pulmonares bilaterales, de naturaleza indeterminada, sin cambios.